INFORME DE TC DE TÓRAX
HALLAZGOS: Traquea y bronquios principales permeables. Corazón de tamaño normal, con adecuada relación ventrículo derecho - ventrículo izquierdo. No hay adenopatías en el mediastino ni derrame pericárdico. La arteria pulmonar es de calibre conservado y se observa permeabilidad del tronco así como de sus ramas principales y segmentarias, sin defectos de llene sugerentes de trombosis. Los campos pulmonares impresionan bien expandidos, sin imágenes de condensación con fenómenos atelectásicos en ambas bases. No se observa derrame pleural.
IMPRESIÓN DIAGNÓSTICA: Examen negativo para TEP